TC DE TÓRAX

ANTECEDENTES:
Examen preoperatorio estenosis aórtica.

DESCRIPCIÓN DE HALLAZGOS:
Tráquea y bronquios permeables, de calibre conservado. No se observan focos de condensación. Banda atelectásica subsegmentaria basal bilateral. Nódulo de 6 mm en el segmento lateral del lóbulo medio. No se observa derrame pleural. Dilatación de aorta ascendente. Mide 47 mm en la raíz aórtica y 54 mm en la porción tubular. El cayado aórtico y aorta descendente tienen calibre conservado. Calcificaciones parietales aórticas que se distribuyen en el cayado y aorta descendente. En la aorta ascendente se observan dos pequeñas placas de calcio hacia la región posterior y superior. Gruesas calcificaciones en la válvula aórtica. Corazón prominente expensas del VI. No se observan adenopatías mediastínicas o hiliares. Bocio leve. Estructura ósea sin lesiones.

IMPRESIÓN:
Valvulopatía aórtica. Aneurisma de aorta ascendente. Pequeño nódulo pulmonar derecho naturaleza indeterminada.